TOMOGRAFÍA COMPUTADA DE TÓRAX

HALLAZGOS:
Signos de lobectomía media e inferior derechas. Tráquea y bronquios principales permeables. No se observa imagen de condensación. Nódulo pulmonar derecho conocido de 3 mm, sin cambios (imagen 149). No han aparecido nódulos sospechosos. Leve cantidad de liquido pleural loculado, de aspecto residual, en el receso costovertebral derecho, sin cambios. Corazón de tamaño normal. Discreta cantidad de liquido pericardico, sin cambios significativos. Grandes vasos mediastínicos permeables y de calibre conservado. No se observa linfonodos mediastinicos aumentados de tamaño. iMPRESIÓN. Control neoplasia pulmonar operada, sin signos de recidiva.